TC de tórax

Descripción de hallazgos:
Grandes vasos mediastínicos de calibre normal. Discreta dilatación y engrosamiento parietal bilateral de bronquios segmentarios y subsegmentarios con algunos tapones mucosos, nódulos centrilobulillares y árbol en brote Patrón de mosaico y áreas hipodensas de menor vascularización, asociado a atrapamiento aéreo en ambos pulmones. Atelectasia parcial de lóbulo superior izquierdo y segmento superior de lóbulo inferior izquierdo, de aspecto cicatrizal asociado a bronquiectasias varicosas/cilíndricas. Pequeño foco de condensación peribroncovascular en el segmento posterior del LSD (imagen 53). Linfonodos mediastínicos calcificados. Corazón de tamaño normal. Calcificaciones parietales de la aorta toráxico y de la arteria coronaria izquierda. No se observan lesiones óseas torácicas traumáticas o destructivas

Impresión:
Bronquiectasias y signos de bronquiolitis constrictiva bilateral, con predominio en lóbulo superior izquierdo. La condensación peribroncovascular en lóbulo superior derecho y las imágenes en árbol en brote pueden indicar cuadro infeccioso agregado.